Hallazgos:
Vía aérea principal permeable, con algunas secreciones en la tráquea. No se observa focos de condensación. Finas opacidades reticulares subpleurales bilaterales, sin panalización. Mínimo enfisema pulmonar paraseptal. Nódulos pulmonares sólidos de 5 mm en el segmento superior del lóbulo inferior derecho (imagen 239), en el segmento lateral del lóbulo medio (imagen 278) y en el segmento basal anteromedial del lóbulo inferior izquierdo de 6 mm (imagen 301). No se observa derrame pleural. Leve dilatación de la aorta ascendente hasta 41 mm. Calcificaciones parietales aórticas. Arteria pulmonar de calibre normal. Corazón de tamaño normal, no se observa derrame pericárdico. No se observan linfonodos mediastínicos mayores de 10 mm, algunos calcificados en la región subcarinal y en el hilio derecho. Esqueleto torácico sin lesiones destructivas.

Impresión:
Mínimo enfisema pulmonar. Fino retículo subpleural, que puede traducir enfermedad pulmonar difusa inicial. Nódulos pulmonares bilaterales de naturaleza indeterminada. Leve dilatación de aorta ascendente. Ateromatosis aórtica.